TC de tórax

Hallazgos:
Árbol traqueo-bronquial principal permeable. Alteración difusa de arquitectura pulmonar de patrón reticular bilateral y difuso, con distribución tanto periférica como peribroncovascular, asociado a bronquiectasias por tracción. No se identifica panal. Respecto al estudio previo la extensión del compromiso pulmonar permanece estable. Material lineal de sutura pulmonar en relación al lóbulo superior derecho y lóbulo medio. Escaso atrapamiento aéreo en adquisiciones en espiración. Nódulos pulmonares menores de 3 mm, inespecíficos (imágenes 64, 108), sin cambios.. Pericardio levemente engrosado. Corazón de tamaño normal. Grandes vasos mediastinicos de calibre y trayecto normales. Ateromatosis aortica leve. No se observan linfonodos mediastinicos aumentados de tamaño. Esqueleto torácico sin lesiones traumáticas ni infiltrativas evidentes.

Impresión diagnóstica:
Signos de enfermedad pulmonar difusa fibrosante, de patrón no consistente con UIP, que ha permanecido estable con respecto a control previo. Nódulos pulmonares de comportamiento benigno. Ateromatosis cálcica aortica.